Hallazgos:
Tráquea y bronquios principales permeables. No hay áreas de condensación, nódulos ni masas pulmonares. En el mediastino no hay adenopatías, tejido tímico de tamaño normal para la edad del paciente. Corazón y vasos del mediastino de calibre y trayecto normal, la aorta torácica no presenta alteraciones parietales. No hay alteraciones del pericardio.

Impresión diagnóstica:
Examen sin hallazgos de significado patológico.